Informe de TC de tórax
Descripción de hallazgos: Se contrasta en forma adecuada la arteria pulmonar y sus ramas. El tronco de la arteria pulmonar se observa de calibre normal. No se identifica defectos de llene sugerentes de trombo, hasta ramas segmentarias. Cámaras cardiacas de tamaño normal. Relación VD/VI menor a 1. Árbol tráqueo-bronquial principal permeable. Grandes vasos mediastínicos de trayecto y calibre normal. El foco de condensación del segmento posterior del lobulo superior derecha ha disminuido en forma importante, Los focos de condensación de los lóbulos inferiores no han experimentado variación significativa, apareciendo sin embargo, componente atelectásico en ambos. Ha aparecido leve derrame pleural bilateral mayor a izquierda. Linfonodo paratraqueal derecho superior, de 11 mm de diámetro.
Impresión: Examen negativo para TEP. Focos de condensación de ambos lóbulos inferiores con mayor componente atelectásico. Regresion del foco de condensación del segmento posterior del lobulo superior derecho. Leve derrame pleural bilateral.